Descripción de hallazgos: Examen técnicamente adecuado, con buena opacificación de la arteria pulmonar y sus ramas. No se observan defectos de llene en el árbol arterial pulmonar compatibles con trombos. Cámaras cardiacas de tamaño conservado, con relación VD/VI < 1. Grandes vasos mediastínicos permeables, de calibre normal. No se observan linfonodos mediastínicos aumentados de tamaño. No se identifica derrame pleural ni pericárdico. Vía aérea principal permeable. Opacidades en vidrio esmerilado en todos los lóbulos, algunas redondeadas, de predominio basal, con distribución periférica y peribroncovascular. Atelectasias subsegmentarias bibasales. No se identifican nódulos sospechosos. Esqueleto torácico sin lesiones traumáticas ni destructivas.
Impresión diagnóstica: Examen sin evidencia de tromboembolismo pulmonar. Neumonía multifocal, con patrón altamente sugerente de COVID-19.